TC de tórax

Antecedente clínico: Sepsis persistente . Aseo quirúrgico por colección del lecho hepático. Hepatocarcinoma, Hallazgos Extenso derrame pleural derecho con fenómenos de atelectasia pasiva en el parénquima pulmonar adyacente, particularmente en el lóbulo inferior. Derrame pleural de leve a moderada cuantía a izquierda, también con fenómenos de atelectasia pasiva en el parénquima pulmonar adyacente. Tráquea y bronquios principales permeables. Estructuras vasculares mediastínicas de trayecto y calibre normales. Escasas densidades en vidrio esmerilado y septos interlobulillares engrosados en los lóbulos superiores, posiblemente por edema. Corazón de tamaño normal. Adenopatía mediastínica prevascular con centro necrótico, sin cambios. Pequeñas adenopatías en relacion a cadenas mamaria interna izquierda, sin cambios. Pequeño trombo en la unión yugulo subclavia izquierda.